Descripción de hallazgos:
Árbol traqueo-bronquial principal permeable. No se observan focos de condensación ni nódulos. No se observan linfonodos mediastínicos aumentados de tamaño. No se observa derrame pleural ni neumotórax. Grandes vasos mediastínicos permeables. Se observa disminución de calibre a nivel de la vena innominada izquierda. Corazón de tamaño conservado.

Impresión:
Examen sin evidencia de disminución de su enfermedad de base.